Tomografía computada de tórax

Hallazgos:
Vía aérea principal permeable. No se observa focos de condensación ni nódulos pulmonares mayores de 5 mm. No se observa derrame pleural. Superficie pleural lisa. Grandes vasos mediastínicos de calibre conservado, permeables. Corazón de tamaño normal. No se observa derrame pericárdico. No se observa adenopatías mediastínicas, hiliares ni axilares según criterio de tamaño. Pequeñas imágenes densas en la mama izquierda y leve retracción de las partes blandas, que pueden ser residuales post tratamiento. Esqueleto torácico sin lesiones destructivas.

Impresión:
Sin evidencias de diseminación secundaria.